Tomografía computada de tórax
Hallazgos: Árbol tráqueo-bronquial principal de calibre normal. Persisten las opacidades en vidrio esmerilado asociadas a un patrón reticular y a bronquiectasias por tracción, de distribución central y periférica de predominio basal, más acentuado a izquierda, las que no muestran cambios significativos respecto a examen anterior. No se identifican imágenes de condensación ni nuevos nódulos. No se observa derrame pleural ni neumotórax. No se observa linfonodos mediastínicos aumentados de tamaño. Grandes vasos mediastínicos de trayecto y calibre normal. Corazón de tamaño normal. Pequeño bolsillo de derrame pericárdico a derecha, sin cambios. Pequeña hernia hiatal por deslizamiento, similar a examen anterior.
Impresión: Hallazgos compatibles con una enfermedad pulmonar intersticial fibrosa, secundaria a colagenopatía, sin cambios significativos respecto a examen anterior.